TC de tórax

Hallazgos:
Árbol traqueo-bronquial principal permeable, con calcificaciones de los cartílagos traqueales y bronquiales. Se observan a nivel del parénquima pulmonar opacidades reticulares interlobulillares, de predominio bibasal y periférico, asociado a bronquiectasias y bronquiolectasias por tracción, con panalización de los segmentos pulmonares más basales. Enfisema pulmonar. Nódulos pulmonares calcificados bilaterales sin significado patológico actual. Grandes vasos mediastínicos de calibre y trayecto conservado. Múltiples placas de ateromatosis cálcica de aorta en todos sus segmentos y a nivel de la bifurcación de la arteria carótida común derecha. Linfonodos mediastínicos levemente aumentados de tamaño. Corazón de tamaño levemente aumentado. Extensas calcificaciones coronarias. Calcificaciones pericárdicas. Superficies pleurales sin alteraciones. No se observa derrame pleural.

Impresión:
Patrón intersticial pulmonar compatible con fibrosis pulmonar secundaria a AR. Enfisema pulmonar. Aterosclerosis aórtica y coronaria.